Tomografía computada de tórax
Descripción de hallazgos: Árbol tráqueo bronquial principal permeable. No se observa foco de condensación. En segmento basal lateral del lóbulo inferior izquierdo se observa 2 nódulos sólidos densamente calcificados, benignos y sin cambios respecto a estudio previo (imagen 245 y 249). No se observa nódulos sospechosos. Mínimo enfisema centrolobulillar, sin cambios. Superficies pleurales y pericardio sin alteraciones. Corazón de tamaño normal. Grandes vasos mediastínicos de calibre y trayecto normales. Linfonodos mediastinales de tamaño normal, algunos con calcificaciones gruesas. Esqueleto torácico sin lesiones infiltrativas.
Impresión diagnóstica: Mínimo enfisema pulmonar. Resto sin hallazgos significativos.